Hallazgos:
Sospecha de cáncer pulmonar, hemoptisis. No se cuenta con exámenes previos. Hallazgos. Vía aérea principal permeable, tráquea y bronquios fuentes dilatados. Engrosamiento leve de las paredes bronquiales. Enfisema pulmonar paraseptal sustancial y centrolobulillar leve. No se observa focos de condensación. Tenue vidrio esmerilado difuso pulmonar bilateral, que se hace mayor hacia las bases, con leve predominio periférico, sin bronquiolectasias por tracción ni panalización. Opacidad nodular focal sólida subpleural adyacente a un quiste, de 11 mm en el segmento apical del lóbulo superior derecho (91). Nódulo sólido subpleural en el segmento basal lateral del lóbulo inferior izquierdo de 7 mm (281) y nódulo sólido de 5 mm en el segmento apical del lóbulo superior derecho (66). Otros pequeños nódulos bilaterales no mayores de 5 mm y nódulos pulmonares poligonales adosados a la pleura, con aspecto linfonodos intrapulmonares. No se observa derrame pleural. Grandes vasos mediastínicos permeables. La aorta ascendente mide 41 mm. Placas de ateroma calcificadas parietales aórticas. Corazón de tamaño normal, no se observa derrame pericárdico. No se identificaron adenopatías. Pequeña hernia hiatal por deslizamiento. Sin lesiones óseas de carácter agresivo. Hemangioma en cuerpo vertebral dorsal medio. Imágenes hipodensas focales en el lóbulo hepático derecho y en el riñón izquierdo, de aspecto quístico. Calcificación de 4 mm en el seno renal derecho, sin hidronefrosis.

Impresión diagnóstica:
Enfisema pulmonar. Opacidad pulmonar focal del lóbulo superior derecho y pequeños nódulos pulmonares bilaterales de naturaleza indeterminada. Signos de enfermedad pulmonar difusa no fibrosante relacionada con hábito tabáquico (neumonía intersticial descamativa). Ateromatosis aórtica. Leve dilatación de aorta ascendente. Nefrolitiasis derecha no obstructiva.